TOMOGRAFÍA COMPUTADA DE TÓRAX

HALLAZGOS:
Árbol traqueobronquial principal permeable. Bronquiectasias cilíndricas en lóbulos inferiores y lóbulo medio. Bronquiectasias y bronquielectasias por tracción de distribución periférica, basal y posterior, con áreas de panal fundamentalmente en lóbulos inferiores, con escaso vidrio esmerilado y retículo. Patrón en mosaico en el lóbulo superior izquierdo. No se observan focos de condensación ni nódulos sospechosos. No se observa derrame pleural ni pericárdico. Leve enfisema pulmonar paraseptal. Corazón de tamaño aumentado. Arteria pulmonar dilatada, mide 31 mm. Menor calibre de vena braquiocefálica izquierda. Linfonodos mediastínicos de tamaño normal, algunos calcificados. Placas de ateroma calcificadas en arterias coronarias, aorta y vasos supraórticos. Stents en territorio de arteria coronaria izquierda. No se observa lesiones de aspecto infiltrativo en esqueleto torácico. Consolidación de fractura en cuerpo de esternón. Marcapaso sobre pectoral mayor izquierdo con electrodos en orejuela derecha y en tercio apical del ventrículo derecho. Algunos divertículos en el colon transverso, sin signos de complicación.

IMPRESIÓN:
Enfermedad pulmonar difusa fibrótica con patrón compatible con UIP. Dilatación de arteria pulmonar. Ateromatosis aortocoronaria y supraórtica.